Hallazgos:
Examen limitado por artefacto de movimiento y respiración del paciente. Árbol traqueo-bronquial principal permeable, con material de sutura y amputación del bronquio al lóbulo medio. Signos de lobectomía del lóbulo medio, asociado a disminución de volumen del pulmón derecho con material de sutura a nivel de la cisura menor. Se observan finas bandas cicatriciales de predominio basal y cambios postquirúrgicos de los arcos costales posteriores de los arcos posteriores de la 4ta a 6ta costillas derechas. Algunas áreas de enfisema centrolobulillar. Pericardio sin alteraciones. Corazón de tamaño normal. Marcapasos bicameral con extremos en aurícula y ventrículo derechos. Placas de ateroma calcificadas en arco aórtico y en coronarias. Grandes vasos mediastínicos de trayecto y calibre normales. La aorta ascendente mide 32 mm y el tronco de la arteria pulmonar mide 28 mm. No se observan linfonodos mediastínicos aumentados de tamaño. Esqueleto torácico sin lesiones infiltrativas evidentes. Nódulos tiroídeos bilaterales.

Impresión:
Cambios postquirúrgicos de una lobectomía derecha, con resección de arcos costales posteriores de la 4ta a 6ta costilla derecha. Enfisema centrolobulillar. Ateromatosis cálcica aórtica y coronaria. Nódulos tiroídeos bilaterales.